Tomografía computada de tórax

Hallazgos:
Examen limitado por artefacto de movimiento respiratorio y adquisición en espiración. Tráquea y bronquios principales permeables. Leve engrosamiento bronquial. No se observa focos de condensación pulmonar. Nódulo solido de 6 mm en el segmento basal posterior del LII (Imagen 215). Superficie pleural y pericárdica sin alteraciones. Corazón de tamaño normal. Calcificaciones en arterias coronarias. No se observa derrame pericárdico. Grandes vasos mediastinicos de calibre y trayecto habituales. Placas ateromatosas aorticas y de vasos supraaórticos. No se identifica linfonodos mediastinicos ni hiliares aumentados de tamaño. Cambios degenerativos multisegmentarios en la columna dorsal. No se identifica lesiones óseas infiltrativas. Hernia hiatal por deslizamiento. Pequeños nódulos hipodensos tiroideos bilaterales.

Impresión diagnóstica:
Nódulo solido en el lóbulo inferior izquierdo, indeterminado. Ateromatosis aortocoronaria. Hernia hiatal. Pequeños nódulos tiroideos bilaterales.